Informe de TC de tórax

Hallazgos:
Examen técnicamente adecuado, con buena opacificación de la arteria pulmonar y sus ramas. No se observan defectos de llene en el árbol arterial pulmonar compatibles con trombos. Tronco de la arteria pulmonar de 23 mm de diámetro aproximado. Cámaras cardiacas de tamaño conservado, con relación VD/VI < 1. Grandes vasos mediastínicos de calibre y trayecto habitual. Ateromatosis calcificada aórtica y en troncos supraaórticos No se identifican adenopatías mediastínicas No se observa derrame pleural ni pericárdico. Árbol traqueo-bronquial principal permeable. Opacidad pulmonar apical derecha de aspecto secuelar, que se extiende al hilio adyacente se asociada a algunas bronquiectasias/bronquiolectasias por tracción. Algunas bandas atelectásicas en las bases de ambos campos pulmonares. No se observan focos de condensación ni nódulos pulmonares de aspecto sospechoso. Esqueleto torácico sin lesiones traumáticas o destructivas evidentes.

Impresión:
Examen sin evidencias de tromboembolismo pulmonar. Ateromatosis calcificada aortica y en troncos supraaórticos.